Hallazgos: Árbol traqueo-bronquial principal permeable. Pulmones presentan engrosamientos lineales del intersticio subpleural e interlobulillar, con extensas bronquiectasias por tracción y algunas zonas panalización escasas, de predominio en los lóbulos inferiores. Al comparar con estudio anterior del año 2013 han aumentado los signos de fibrosis. No se visualizan áreas de condensación, nódulos o signos de atrapamiento aéreo. No se observan signos sospechosos de un compromiso infeccioso sobreagregado. No se observa derrame pleural. Corazón de tamaño normal. Ateromatosis aórtica y de arterias coronarias. Arteria pulmonar dilatada, mide 36 mm en el tronco. No se observan linfonodos mediastínicos mayores de 10mm. Esqueleto torácico sin lesiones infiltrativas ni traumáticas.
Impresión: Hallazgo compatibles con enfermedad pulmonar intersticial fibrosa, con signo de progresión al comparar con estudio previo. No se observan hallazgos sugerentes de neumonía. Aumento de calibre de la arteria pulmonar. Aterosclerosis aórtica y coronaria.